Informe de TC de tórax

Descripción de hallazgos:
Árbol traqueo-bronquial principal permeable. Atelectasias subsegmentarias en ambos lóbulos inferiores, lóbulo medio y língula. No se observan imágenes de condensación ni nódulos. Superficies pleurales y pericardio sin alteraciones. Pequeñas hernias diafragmáticas posteriores bilaterales, con contenido adiposo, sin significado patologico. Corazón de tamaño normal. Grandes vasos mediastínicos de trayecto y calibre normales. El tronco de la arteria pulmonar mide 25 mm. Ateromatosis cálcica de la aorta y de la arteria siubclavia izquierda. No se observan linfonodos mediastínicos aumentados de tamaño. Aumento de tamaño de la glándula tiroides, de aspecto heterogéneo, con una imagen quística en lóbulo derecho. Esqueleto torácico sin lesiones. Sutura de alambre esternal.

Impresión diagnóstica:
Sin evidencia de diseminación toracica. Ateromatosis cálcica de la aorta. Bocio nodular.